DESCRIPCIÓN DE HALLAZGOS:
No observo nódulos o masas pulmonares. No se observa lesión a nivel del muñón del lobulo inferior izquierdo. No se observa linfonodos mediastínicos aumentados de tamaño. Las estructuras vasculares mediastínicas y el corazón se observan de características morfológicas normales. No se observa derrame pleural. No se observa lesiones en el esqueleto visible. En cuadrantes superiores de la mama izquierda se observa una imagen nodular de 13 mm. de diámetro.

IMPRESIÓN DIAGNÓSTICA:
Lobectomía inferior izquierda. No se observa signos de recidiva local. Nódulo mamario izquierdo.